Descripción de hallazgos:
Árbol traqueo bronquial principal permeable. Parénquima pulmonar sin imágenes de condensación ni nódulos pulmonares mayores de 4 mm.. Pequeño quiste pulmonar en el segmento basal medial del lóbulo inferior izquierdo, de 14 mm y algunas imágenes de enfisema paraseptal. Algunas bandas atelectásicas bibasales. Corazón de tamaño normal. No se observa derrame pericárdico. Tronco de la arteria pulmonar aumentada de calibre, que mide hasta 34 mm. Restantes vasos mediastínicos son de trayecto y calibre normales. Placas de ateroma mixtas en el arco aórtico y troncos supraaórticos. No se observa linfonodos mediastínicos aumentados de tamaño. No se observa derrame pleural. Pequeña hernia hiatal por deslizamiento. Esqueleto torácico sin lesión destructiva. Cambios degenerativos multisegmentarios de la columna dorsal.

Impresión:
Aumento de calibre del tronco de la arteria pulmonar. Pequeña hernia hiatal por deslizamiento. Mínimo enfisema pulmonar.